TC de tórax

Descripción de hallazgos:
Árbol tráqueo-bronquial principal permeable. Grandes vasos mediastínicos de trayecto y calibre normal. Neumotorax derecho que determina leve desplazamiento del mediastino a contralateral , sin angulacion de grandes vasos. Neumomediastino con extensión cervical y enfisema de partes blandas en hemitórax derecho con compromiso de región dorsal Bronquiectasias cilindricas en lóbulos superiores bilateral asociadas a opacidades reticulares gruesas de predominio peribronquial. No se demostro fistula bronco pleural en este examen. Tubo de drenaje con extremo en región apical del hemitorax derecho Leve derrame pleural bilateral, mayor a derecha. No se observa linfonodos mediastínicos aumentados de tamaño. Corazón de tamaño normal.

Impresión diagnóstica:
Neumotórax derecho, asociado a neumomediastino y enfisema de partes blandas ipsilateral. Enfermedad pulmonar difusa.